Tomografía computada de tórax

Hallazgos:
Árbol tráqueo-bronquial principal permeable. Pulmones adecuadamente insuflados, sin imágenes de condensación ni nódulos. Superficies pleurales y pericardio sin alteraciones. Corazón de tamaño normal. Leve dilatación de la aorta ascendente, alcanza hasta 40 mm. Restantes vasos mediastínicos de trayecto y calibre normales. Tronco de la arteria pulmonar de 23 mm de diámetro. No se observa linfonodos mediastínicos aumentados de tamaño. Esqueleto torácico sin lesiones.

Impresión diagnóstica:
Sin evidencia de diseminación en el tórax de primario conocido. Leve dilatación de aorta ascendente.